Hallazgos: Árbol tráqueo-bronquial principal permeable. Tronco de la arteria pulmonar de 32 mm. Ateromatosis calcificada en arco aórtico y aorta descendente. Escasas imágenes de enfisema. Densidades reticulares intralobulillares de predominio periférico hacia ambas bases, asociado a bronquiolectasias por tracción y bronquiectasias segmentarias/subsegmentarias de los lóbulos inferiores. No se observa panalización. Nódulos sólidos de 5 mm (imagen 52) en el segmento superior del LII y otro de 12 mm en el segmento superior del LID (imagen 91), este último adosado a la cisura, lenticular, con aspecto de linfonodo. No se observa derrame pleural. Adenopatías mediastínicas subaórticas de hasta 10 mm. Corazón de tamaño normal. Leve dilatacion del esófago.
Impresión diagnóstica: Enfermedad pulmonar intersticial difusa fibrótica, con patrón de posible UIP. Aumento de calibre de la arteria pulmonar. Nódulos pulmonares bilaterales de naturaleza indeterminada.